TC de tórax

Hallazgos:
Árbol tráqueo-bronquial principal permeable. Grandes vasos mediastínicos de trayecto y calibre normal. Pulmones bien insuflados, sin imágenes de condensación. Pequeñas opacidades reticulares intralobulillares y en vidrio esmerilado basales periféricas que persisten en la adquisición en prono. No se observa signos de fibrosis pulmonar. Pequeño nódulo calcificado de 3 mm adyacente a cisura en el segmento superior del LII. No se observa derrame pleural. No se observa linfonodos mediastínicos aumentados de tamaño. Corazón de tamaño normal. Aorta con calcificaciones parietales.

Impresión diagnóstica:
Los hallazgos son compatibles con enfermedad pulmonar intersticial inicial. Ateromatosis aórtica.